Tomografía computada de tórax
Hallazgos: Examen artefacto por movimiento respiratorio, buena opacificación de la arteria pulmonar y sus ramas. No se observan defectos de llene en el árbol arterial pulmonar compatibles con trombos de aspecto agudo. En algunas ramas segmentarias del lóbulo superior derecho, segmento lateral del lóbulo medio y lóbulos inferiores se observa imágenes lineales hipodensas en el lumen, que pueden corresponder a trombos antiguos. Tronco de la arteria pulmonar de 33 mm de diámetro. Cámaras cardiacas de tamaño conservado, con relación VD/VI < 1. Aorta torácica de calibre normal, con algunas calcificaciones parietales. Árbol traqueo-bronquial principal permeable. No se observa focos de condensación ni nódulos sospechosos. Leve a moderado derrame pleural bilateral, algo mayor a derecha, asociado a atelectasias de los segmentos basales de los lóbulos inferiores. No se observa linfonodos mediastínicos aumentados de tamaño. Catéter venoso central izquierdo insinuado en vena cava superior. Sonda enteral de trayecto esofágico, con extremo distal en abdomen. Esqueleto torácico sin evidencia de lesiones destructivas. Disminución de altura de los cuerpos vertebrales de T4, T8 y T9. Fractura sin desplazamiento significativo del tercio medio del cuerpo esternal, con leve aumento de volumen de las partes blandas adyacentes.
Impresión: Examen sin evidencias de tromboembolismo pulmonar agudo. Dilatación de la arteria pulmonar que podría estar en contexto de hipertensión pulmonar. Las imágenes descritas en ramas segmentarias arteriales pulmonares plantea el diagnóstico de tromboembolismo pulmonar crónico. Leve derrame pleural bilateral Ateromatosis aórtica. Fractura esternal no desplazada y fracturas vertebrales dorsales.